DESCRIPCIÓN DE HALLAZGOS: Árbol traqueo bronquial principal permeable. Persiste leve engrosamiento difuso de las paredes bronquiales. Significativa disminución de las imágenes nodulares del lóbulo superior derecho, persistiendo sólo tenues opacidades en vidrio esmerilado mal definidas en el segmento posterior. Hipodensidad del parénquima de los segmentos posterior y apical del lóbulo superior derecho. Han aparecido pequeño nódulo sólido de 2 mm en el segmento apicoposterior del lóbulo superior izquierdo (imagen 87). No se observa otros nódulos. No se observa derrame pleural. Pericardio fino. Corazón de tamaño normal. Calcificaciones en el plano de la válvula aórtica y en las arterias coronarias. Grandes vasos mediastínicos de calibre y trayecto normales. Ateromatosis aórtica y de vasos supraaórticos parcialmente calcificada, con ulceración a nivel del arco y aorta descendente, sin cambios significativos respecto estudio previo. no se observa adenopatías. Reservorio de quimioterapia en el espesor del tejido celular subcutáneo de la región pectoral derecha con extremo distal de vena cava superior. Hemangiomas en los cuerpos vertebrales T6, T10 y T11, estables. No se observa lesiones óseas infiltrativas.
IMPRESIÓN: Resolución casi completa de las opacidades nodulares en el lóbulo superior derecho, así como de la adenopatía subclavia izquierda. Ateromatosis aortocoronaria y de troncos supraaórticos, con ulceración a nivel del arco y aorta descendente, sin cambios. Aparición de pequeño nódulo pulmonar en el lóbulo superior izquierdo, inespecífico.